TOMOGRAFÍA COMPUTADA DE TÓRAX

HALLAZGOS:
Vía aérea principal permeable. No se observa focos de condensación. Pequeños nódulos pulmonares bilaterales de hasta 4 mm, de predominio en lóbulos superiores, estables en tamaño. No han aparecido otros nódulos. Superficie pleural lisa, sin derrame. Grandes vasos mediastínicos permeables y de calibre conservado. Extensas placas de ateroma parcialmente calcificadas aórticas y en troncos supraaórticos, en la aorta descendente de superficie irregular. Corazón de tamaño conservado. Calcificaciones en arterias coronarias, no se observa derrame pericárdico. No se identifica adenopatías. Prótesis mamarias. No se observa lesiones óseas destructivas. Cambios degenerativos en columna cervical inferior. Secuelas de fracturas costales posteriores derechas.

IMPRESIÓN:
Pequeños nódulos pulmonares bilaterales sin cambios. Ateromatosis aortocoronaria.